TC de tórax

Hallazgos:
Árbol traqueobronquial principal permeable en el pulmón izquierdo. Oclusión bronco vascular del LSD, secundario a masa de 12 por 7 cm, de bordes espiculados, con pequeñas calcificaciones en su espesor, contacta ampliamente la pleura parietal y mediastínica, ha aumentado de tamaño. Múltiples nódulos pulmonares de hasta 18 mm de diámetro mayor, en mayor número y tamaño. Adenopatías hiliares y mediastínicas de mayor tamaño, a modo de ejemplo una adenopatía paratraqueal derecha mide 14 mm, versus 9 mm en estudio previo. Enfisema pulmonar severo centrolobulillar y paraseptal, de distribución difusa. No se observa derrame pleural. Grandes vasos mediastínicos de trayecto normal. Dilatación de aorta ascendente a 41 mm, sin cambios. Placas ateromatosas calcificadas en aorta abdominal, torácica, coronarias y vasos supra-aórticos. Resto del examen sin cambios significativos.

Impresión diagnóstica:
Neoplasia broncogénica avanzada, que respecto a estudio previo muestra aumento de tamaño de lesión primaria e implantes mediastínicos, y aumento del número y tamaño de los implantes pulmonares. Enfisema pulmonar severo sin cambios Ateromatosis aórtica y de vasos supra-aórticos